Informe de TC de tórax

Hallazgos:
Árbol traqueobronquial principal permeable. No se evidencia focos de condensación pulmonar. Leve engrosamiento bronquial central, asociado a algunas imágenes diverticulares en bronquios principales. Persisten las múltiples imágenes nodulares en ambos campos pulmonares, la mayor de 3,5 mm en el segmento superior del lóbulo inferior izquierdo. El nódulo en vidrio esmerilado descrito previamente en el segmento basal posterior del lóbulo inferior izquierdo ha desaparecido. Nódulo calcificado de 5 mm en el segmento lateral del lóbulo medio. No se observan signos de derrame pleural ni neumotórax. Grandes vasos mediastínicos de calibre y trayecto conservado. Se observan múltiples placas de ateromas calcificadas a nivel de arteria braquiocefálica y aorta, al igual que en arterias coronarias. Corazón de tamaño conservado. No se evidencian linfonodos aumentados de tamaño a nivel mediastínico ni hiliar.

Impresión diagnóstica:
Múltiples pequeños nódulos pulmonares de naturaleza indeterminada, sin variaciones salvo resolución del nódulo de vidrio esmerilado. Ateromatosis cálcica aórtica y coronaria. Engrosamiento bronquial asociado a imágenes diverticulares que puede estar en contexto de bronquitis crónica.